TC de tórax
Descripción de hallazgos: Tráquea y bronquios fuentes permeables. Extenso neumomediastino y enfisema de las partes blandas de la región cervical y pared toracoabdominal bilateral, mayor a derecha, asociada a neumotórax laminar bilateral y mínima cantidad de gas en el canal raquídeo. Retroneumoperitoneo y neumoperitoneo moderados. No se observa focos de condensación. Fenómenos atelectásicos en los lóbulos inferiores y lóbulo superior izquierdo. Opacidad nodular de 12 mm en segmento apicoposterior del lóbulo superior izquierdo. Líquido pleural laminar bilateral. Grandes vasos mediastínicos de calibre conservado, con placas de ateroma parietales aórticas y en troncos supraaórticos calcificadas. Corazón de tamaño conservado. Calcificaciones en arterias coronarias. Leve cantidad de líquido pericárdico. Linfonodos mediastínicos de tamaño conservado. Signos de mastectomía izquierda, con algunos nódulos calcificados en la región pectoral ipsilateral. Imagen nodular sólida de 21 mm en la región mamaria derecha. Alteración de la densidad ósea del esqueleto torácico, con algunas imágenes escleróticas y otras áreas radiolúcidas.
Impresión: Severo neumomediastino, moderado enfisema de partes blandas cervical y toracoabdominal bilateral, retroneumoperitoneo y neumoperitoneo y leve neumoraquis y neumotórax bilateral. Opacidad nodular focal en lóbulo superior izquierdo de naturaleza indeterminada. Ateromatosis cálcica aórtica, de troncos supraaórticos y arterias coronarias. Alteración de la densidad del esqueleto torácico, sugerentes de implantes secundarios.